INFORME DE TC DE TÓRAX
HALLAZGOS: Tráquea y bronquios principales permeables. Hay algunos nódulos no calcificados en el parénquima pulmonar, uno de 3,9 mm en el segmento basal posterior del lóbulo inferior izquierdo, uno de 8 mm en el segmento basal lateral del lóbulo inferior derecho como una opacidad aplanada periférica de aproximadamente 7 mm en el segmento lateral del lóbulo medio. Hay un nódulo inferior a 2 mm en el segmento apical del lóbulo superior derecho. Todos estos nódulos mencionados permanecen sin variación significativa respecto a estudio previo. No se observa derrame pleural. En el mediastino no se observan adenopatías y las estructuras vasculares son de calibre normal. Corazón de tamaño normal. No hay alteraciones pericárdicas. En forma incidental hay disminución de la densidad del hígado.
IMPRESIÓN: Control de sarcoidosis, pequeños nódulos pulmonares de aspecto indeterminado, estables. Esteatosis hepática difusa.